TC de tórax

Hallazgos:
Calcificaciones de cartílagos traqueales. Tráquea y bronquios principales de calibre normal. Bronquiectasias cilíndricas y bronquioloectasias de los segmentos periféricos apicales de lóbulos superiores. Además se observan bronquiectasias en el lóbulo medio y língula con atelectasia parcial e imágenes lineares densas de aspecto cicatricial que estaban presentes en estudio previo. Múltiples imágenes nodulares, centrolobulillares, la mayoría de ellas con morfología de árbol en brote de predominio en lóbulos inferiores, segmento anterior de lóbulo medio, língula y en menor medida de lóbulos superiores, que ya estaban descritos en estudio previo, sin embargo actualmente de mayor extensión y cuantía. Son visibles algunos fenómenos de impactación mucosa bronquial distal bilaterales, de predominio en lóbulos inferiores. No se observa condensaciones o nódulos sospechosos. No se aprecia derrame pleural ni pericárdico. Linfonodos mediastínicos menores de 10 mm. Aorta torácica con ateromatosis cálcica difusa, de calibre normal. Esqueleto torácico sin lesiones traumáticas ni infiltrativas.

Impresión:
Bronquiectasias bilaterales con predominio en el lóbulo medio y língula Hallazgos compatibles con bronquiolitis infecciosa. La distribución de las alteraciones plantea la posibilidad de una infección por micobacteria atípica (MAC).